TC de tórax
Hallazgos: Masa en lóbulo inferior izquierdo, mide en este control 3,6 cm de diámetro mayor, se asocia derrame pleural loculado, los cuales no presentan variación significativa en comparación a examen previo. Signos de linfangitis sin variaciones. Nódulos pulmonares derechos, menores de 5 mm, sin variación. Adenopatías axilares izquierdas, mediastínicas y paracardiacas de hasta 18 mm, sin cambios. Grandes vasos mediastínicos de trayecto y calibre normal. Corazón de tamaño normal.
Impresión: Control Ca pulmonar, sin variación significativa en comparación a examen previo.